INFORME DE TC DE TÓRAX

HALLAZGOS:
Árbol traqueo-bronquial principal permeable. No se observan focos de condensacion ni nódulos sospechosos. Imagenes reticulares intralobulillares y pequeños focos de consolidacion de predominio subpleural, sin un claro gradiente craneo-caudal, asociadas a bronquiolectasias por tracción. No se observan areas de panalización. Escaso enfisema centrolobulillar. No hay derrame pleural, pericardio sin alteraciones. Corazon de tamaño normal. Grandes vasos mediastinicos de trayecto y calibre normales. Calcificaciones parietales de aorta y troncos supra-aorticos. No se observan linfonodos mediastinicos aumentados de tamaño. Esqueleto torácico sin lesiones de aspecto agresivo. Nodulo tiroideo de 5 mm a nivel del lóbulo derecho. Imagenes de aspecto quistico en segmentos hepáticos IVa y III, la mayor de 9 mm.

IMPRESIÓN:
Enfermedad pulmonar intersticial fibrosa con patron no consistente con UIP. Leve enfisema pulmonar.